Tomografía computada de tórax
Hallazgos: Árbol traqueo-bronquial principal permeable. Traqueocele posterolateral derecho. No se observan focos de condensación. Nódulo en vidrio esmerilado de 5 mm ubicado en segmento ápico posterior del lóbulo superior izquierdo (imagen 70). Nódulo de 2 mm, en el segmento posterior del lóbulo superior derecho adosado a la cisura mayor, probablemente un linfonodo intrapulmonar. Nódulos de 6 y 3 mm con patrón de calcificación benigna, ubicados en segmento basal posterior del lóbulo inferior derecho y segmento basal lateral del lóbulo inferior izquierdo, respectivamente (imágenes 217 del y 236). Enfisema paraseptal leve con predominio en lóbulo superior izquierdo. Superficies pleurales y pericardio sin alteraciones. Corazón de tamaño normal. Grandes vasos mediastínicos de calibre conservado. No se observan adenopatías mediastínicas ni hiliares. Adenopatías axilares izquierdas, la de mayor tamaño mide 31 mm en el eje menor. Esqueleto torácico sin lesiones de aspecto agresivo. Espondilosis dorsal.
Impresión diagnóstica: Pequeño nódulo en vidrio esmerilado en el del lóbulo superior izquierdo de naturaleza indeterminada. Enfisema pulmonar paraseptal leve. Adenopatías axilares izquierdas.